TC de tórax
Antecedentes: Neoplasia de colon. Etapificación.
Hallazgos: Tráquea y bronquios permeables. No se observan focos de condensación. Bandas atelectásicas basales bilaterales mayores en el lóbulo inferior izquierdo. Nódulo de 3 mm en la língula (imagen 170). Nódulo de 3 mm el lóbulo superior derecho (imagen 83). No se observa derrame pleural. Arteria pulmonar de calibre conservado. Aumento de calibre de la aorta ascendente, mide hasta 43 mm. Placas de ateroma en arterias coronarias. Corazón con prominencia del VI. No se observan adenopatías hiliares o mediastínicas. Linfonodos cervicales inferiores y axilares normales. Pequeña hernia hiatal por deslizamiento. Estructura ósea sin lesiones destructivas o infiltrativas.
Impresión: Pequeños nódulos pulmonares inespecíficos. Bandas atelectásicas basales bilaterales, mayores a izquierda. Dilatación de aorta ascendente. Aterosclerosis coronaria.